INFORME DE TC DE TÓRAX

HALLAZGOS:
Tráquea y bronquios principales permeables. Pulmones adecuadamente insuflados, sin imágenes de consolidación o masas. Superficies pleurales libres. No hay derrame pericárdico. La aorta y arteria pulmonar son de calibre normales. Corazón de tamaño conservado.

IMPRESIÓN DIAGNÓSTICA:
Estudio sin evidencia de diseminación torácica ni cambios significativos respecto a estudio previo.